Descripción de hallazgos:
Árbol traqueo-bronquial principal permeable, con escasas secreciones traqueales No se observan imágenes de condensación. Tenues opacidades reticulares periféricas en el lóbulo inferior derecho. Opacidades reticulares en segmento basal medial del LID asociado a algunas bronquiectasias por tracción adyacente a zona de osteofito cuerpo vertebral. Se observa nódulo en segmento basal lateral del LID de 5mm (imagen 111), de naturaleza indeterminada y otro nódulo calcificado de 4mm en lingula (imagen 107), de carácter benigno. Superficies pleurales sin alteraciones. Corazón de tamaño normal. Pericardio normal. Leve ateromatosis cálcica aortica y coronaria Grandes vasos mediastínicos de trayecto y calibre normales. No se observan linfonodos mediastínicos aumentados de tamaño. Algunos de ellos presentan calcificación. Depresión de plataforma superior de L1 Signos degenerativos de cuerpos vertebrales dorsales. Fracturas de aspecto antiguo costales izquierdas arco posterior de 8va a 10ma

Impresión:
Tenues cambios fibroticos en base pulmonar derecha. Nódulos pulmonar derecho, de naturaleza indeterminada. Ateromatosis coronario- aortica. Acuñamiento vertebra L1. Fracturas costales antiguas izquierdas.